Informe de TC de tórax

Hallazgos:
Tráquea y bronquios principales permeables. No se observan imágenes de condensación ni nódulos pulmonares sospechosos. Nódulo calcificado en lóbulo medio, benigno. Pericardio sin alteraciones. No se observa derrame pleural. Grandes vasos mediastínicos de calibre y trayecto normales. Corazón de tamaño normal. No se observan adenopatías mediastínicas. Esqueleto torácico sin lesiones de aspecto infiltrativo ni destructivas evidentes.

Impresión diagnóstica:
Examen sin evidencia de diseminación torácica.